Hallazgos:
Árbol tráqueo-bronquial principal permeable, con engrosamiento del intersticio axial y periférico en ambos pulmones, mayor a izquierda, lo que ha aumentado significativamente con respecto a control previo. Han aparecido focos de condensación en el segmento anterior y lingular del lóbulo superior izquierdo, y segmentos basales del lóbulo inferior izquierdo. Opacidades reticulares y bronquiolectasias en el vértice lóbulo superior derecho, sin variaciones significativas. Grandes vasos mediastínicos de trayecto y calibre normales, con placas de ateroma calcificadas en aorta y troncos supraaorticos. No se observa derrame pleural. Engrosamiento pleural izquierdo que ha aumentado respecto a exámenes previos, asociado a imágenes hiperdensas en su espesor hacia el lóbulo inferior. Linfonodos paracardiacos, axilares bilaterales y mamarios bilaterales de hasta 10 mm. Corazón de tamaño normal. Leve derrame pericárdico asociado a aumento de la densidad del tejido adiposo del mediastino. Nódulo sólido quístico tiroideo izquierdo de 22 mm. Nódulo sólido mamario derecho de 10 mm.

Impresión diagnóstica:
Hallazgos sugerentes de linfangitis carcinomatosa bilateral. Adenopatías axilares, paracardiacas y mamarias internas. Engrosamiento pleural izquierdo de mayor cuantía que en examen previo. Signos sugerentes de infiltración neoplásica pericárdica y mediastínica. Nódulo mamario derecho. Nódulo tiroideo izquierdo.